DESCRIPCIÓN DE HALLAZGOS:
Examen técnicamente adecuado, con buena opacificación de la arteria pulmonar y sus ramas. No se observan defectos de llene en el árbol arterial pulmonar compatibles con trombos. Tronco de la arteria pulmonar de 29 mm de diámetro. Aumento del diámetro de la arteria principal derecha, mide 42 mm. Aumento global del tamaño cardíaco, con relación VD/VI < 1. Pericardio sin alteraciones. Grandes vasos mediastínicos sin alteraciones. Algunas placas de ateroma parcialmente calcificadas en el arco aórtico. No se observan linfonodos mediastínicos aumentados de tamaño. Derrame pleural bilateral leve, mayor a derecha, con densidad líquida, sin signos de loculación. Árbol traqueo-bronquial principal permeable. No se observan imágenes de condensación. Discretas opacidades en vidrio esmerilado asociado a engrosamiento septal del liso bilateral de predominio periférico y hacia las bases sugerentes de congestión. Bandas atelectásicas basales izquierdos. No se observan nódulos mayores de 6 mm. Esqueleto torácico sin lesiones. Espondilosis dorsal. En el segmento hepático VIII se identifica imagen nodular calcificada, de 42 mm.

IMPRESIÓN:
Examen sin evidencias de tromboembolismo pulmonar. Signos de congestión pulmonar caracterizados por discretas opacidades en vidrio esmerilado, engrosamiento septal liso bilateral, derrame pleural bilateral, de mayor cuantía a derecha y a cardiomegalia global.